TC de tórax
Hallazgos: Vía aérea principal permeable. Tubo traqueal con extremo a 38 mm de la carina. Vía venosa yugular derecha con extremo a nivel de la confluencia yugulosubclavia derecha. Sonda enteral con extremo en estómago. Ascenso del hemidiafragma derecho. Condensación y atelectasia completa del lóbulo medio, lóbulos inferiores y parcial del lóbulo superior izquierdo. Moderado derrame pleural izquierdo, con densidad de líquido. Corazón aumentado de tamaño. Pericardio sin alteraciones. Grandes vasos mediastínicos de calibre conservado. El tronco de la arteria pulmonar mide 29 mm. Placas de ateroma calcificadas en aorta y ramas supraaórticas. Linfonodos mediastínicos de tamaño normal. Pequeña calcificación tiroidea izquierda. Esqueleto óseo sin alteraciones.
Impresión diagnóstica: Condensación y atelectasia del lóbulo medio y lóbulos inferiores y atelectasia parcial del lóbulo superior izquierdo. Moderado derrame pleural izquierdo. Ateroesclerosis aortocoronaria.